TOMOGRAFÍA COMPUTADA DE TÓRAX

HALLAZGOS:
Reservorio de quimioterapia en pared torácica superior izquierda, con extremo distal del catéter a nivel de la vena cava superior. La tráquea y los bronquios principales se encuentran permeables. No hay lesiones endoluminales ni evidencias de bronquiectasias. Pulmones bien expandidos, nódulo subpleural de 3 mm en el segmento basal lateral del lóbulo inferior derecho y algunos nódulos subpleurales en la cisura mayor izquierda, sin variaciones. Algunas bronquiectasias cilíndricas y áreas de retracción del parénquima en el campo derecho, sin variación. No observo nuevas lesiones pulmonares. Las adenopatías supra aórticas han disminuido de tamaño a modo de ejemplo un ganglio ubicado lateral a la subclavia izquierda pasó de 22 mm en el estudio previo a 11 en el estudio actual. Una adenopatía retroesofágica pasó de 17 mm a 10 mm en el estudio actual. Una adenopatía para aórtica, retro esofágica por debajo de la carina pasó de 20 a 15 mm. Una adenopatía supradiafragmática en el paquete adiposo epipericárdico izquierdo, pasó de 10 a 6 mm. No hay adenopatías axilares. No observo nuevas adenopatías. La aorta y la arteria pulmonar son de calibre normal. Corazón de tamaño conservado. No hay derrame pleural ni pericárdico. No hay lesiones óseas sospechosas.

IMPRESIÓN DIAGNÓSTICA:
Control de linfoma en que persisten adenopatías mediastínicas de predominio en la región supra aórtica y para esofágica, todas de menor tamaño con respecto a tomografía de diciembre 2012. Pequeños nódulos pulmonares estables, inespecíficos.